Tomografía computada de tórax

Hallazgos:
Adecuado contraste de la arteria pulmonar y sus ramas, no se identifica trombos. Tronco arterial pulmonar de calibre conservado, mide 27 mm. Corazón aumentado de tamaño por dilatación del VI, mide aproximadamente 54 mm, también presenta engrosamiento difuso de las paredes. No se observa derrame pericárdico. Dilatación de la aorta ascendente, mide 42 mm. Leve derrame pleural izquierdo. No se observa adenopatías. Sonda enteral avanzada a abdomen. Vía aérea principal permeable, con extensas secreciones en la tráquea proximal. No se observa focos de condensación. Opacidades reticulares y en vidrio esmerilado subpleurales en los lóbulos inferiores, con algunas bronquiectasias y bronquiolectasias por tracción. Nódulo sólido de 7 mm en la língula (imagen 146) Esqueleto torácico sin lesiones infiltrativas. Secuelas traumáticas en el húmero derecho. Signos de mastectomía derecha.

Impresión diagnóstica:
Sin evidencias de tromboembolismo pulmonar. Dilatación e hipertrofia ventricular izquierda. Dilatación de aorta ascendente. Enfermedad pulmonar difusa con algunos elementos de fibrosis. Nódulo pulmonar izquierdo de naturaleza indeterminada. Leve derrame pleural izquierdo.